Tomografía computada de tórax

Antecedentes clínicos:
Neoplasia de colon derecho. Se compara con tomografía de abril de 2019.

Descripción de hallazgos:
Vía aérea permeable. No se observan focos de condensación ni nódulos sospechosos. Pleura normal. Aorta y arteria pulmonar sin cambios. Ateromatosis aórtica. Dilatación de arterias bronquiales presente previamente. Corazón normal. Linfonodos hiliares y mediastínicos de tamaño normal. Esófago de grosor conservado. Estructura ósea sin lesiones.

Impresión diagnóstica:
Examen sin evidencia de diseminación en el tórax.